TC DE TÓRAX
ANTECEDENTES CLÍNICOS: Obesidad, tabaquismo. No se cuenta con exámenes previos.
HALLAZGOS: Vía aérea principal permeable, con aumento de grosor de sus paredes. No se observa focos de condensación. Leve a moderado enfisema pulmonar de predominio paraseptal, con algunas opacidades en vidrio esmerilado adyacentes a los focos de enfisema. 2 nódulos calcificados en el lóbulo superior derecho, benignos. Algunos nódulos pulmonares bilaterales, el mayor alargado paracisural izquierdo de 11 mm, este último puede corresponder a linfonodo intrapulmonar. No se observa derrame pleural. Grandes vasos mediastínicos permeables y de calibre conservado. Corazón de tamaño normal. No se observa adenopatías mediastínicas ni axilares. Imagen hipodensa hepática en el segmento VII de 27 mm, posiblemente quiste. Esqueleto torácico sin lesiones destructivas.
IMPRESIÓN: Enfisema pulmonar. Pequeños nódulos pulmonares bilaterales de naturaleza indeterminada.